TOMOGRAFÍA COMPUTADA DE TÓRAX
HALLAZGOS: Vía aérea principal permeable. No se observa focos de condensación. Tenues opacidades en vidrio esmerilado bilaterales parcheadas asociadas a leve engrosamiento septal liso bilateral. Nódulos pulmonares sólidos bilaterales distribución aleatoria, varios de mayor tamaño que en examen previo, como ejemplo, un nódulo del segmento anterior del lóbulo superior derecho que medía 5 mm mide 8 mm (imagen 91) y otro nódulo del mismo segmento que medía 3 mm ahora mide 5 mm (imagen 84). Se han resuelto los focos de condensación de los lóbulos inferiores. No se observa derrame pleural. Grandes vasos mediastínicos permeables y de calibre conservado. Placas de ateroma calcificadas aórticas y en troncos supraaórticos. Corazón de tamaño normal. Calcificación del anillo mitral. No se observa adenopatías mediastínicas. Esqueleto torácico sin lesiones de tipo infiltrativo. Pequeña costilla cervical derecha, como variante anatómica. Leve aumento de volumen de las partes blandas adyacentes al extremo proximal de la clavícula derecha, presente en estudio previos, inespecífico y sin cambios significativos.
IMPRESIÓN: Nódulos pulmonares bilaterales compatibles con implantes secundarios, varios de mayor tamaño que en examen previo. Vidrio esmerilado bilateral y discreto engrosamiento septal, que puede corresponder a edema o a enfermedad pulmonar difusa. Ateromatosis aórtica.